Tomografía computada de tórax

Hallazgos:
Árbol tráqueo-bronquial principal permeable. Grandes vasos mediastínicos de trayecto y calibre normal. Placas de ateroma calcificadas en arco aórtico y arterias coronarias. Pulmones bien insuflados. Han regresado casi completamente los focos de condensación y vidrio esmerilado observados en estudio previo y han evolucionado a tenues imágenes de vidrio esmerilado en estas mismas zonas. No han aparecido otros focos. Bandas atelectásicas subsegmentarias en segmento lingular inferior y LII. Nódulo calcificado de 4 mm en el plano de la cisura mayor. No se observa derrame pleural. No se observa linfonodos mediastínicos aumentados de tamaño. Corazón de tamaño normal. Hernia diafragmática posterior bilateral con contenido adiposo. Signos de daño hepático crónico y colelitiasis como hallazgo incidental.

Impresión:
Regresión casi completa del compromiso parenquimatoso visible en estudio anterior. Ateromatosis aórtica y de arterias coronarias.